TC de tórax

Hallazgos:
Árbol tráqueobronquial principal permeable. Tenue vidrio esmerilado subpleural bibasal, algo mayor a izquierda, sin panalización, sin cambios significativos. No se observa imágenes de condensación ni nódulos pulmonares mayores a 5 mm. Superficie pleural y pericardio sin alteraciones. Tronco de la arteria pulmonar de calibre normal, mide 25 mm de diámetro. Corazón aumentado tamaño, relación VD / VI <1, con aumento de tamaño de la aurícula izquierda. Prótesis valvular aórtica. Calcificación coronaria. Dilatación aneurismática de la aorta ascendente, mide 43 mm de diámetro. Calcificación severa del arco aórtico y moderada de segmento descendente aorta torácica y de vasos supraaórticos. Linfonodos mediastínicos de tamaño conservado. Marcapasos en pared torácica superior izquierda, electrodo en la orejuela izquierda y la región apical del VD. Disminución de calibre de las venas yugular interna y braquiocefálica izquierdas, con desarrollo de abundante circulación colateral, sin cambios- Acuñamiento anterior del cuerpo vertebral de T11 y leve acuñamiento de L1, sin cambios. Alambres de esternotomía continuos. Hígado cirrótico, con ascitis leve y circulación colateral. Prótesis biliar.

Impresión:
Dilatación de la aorta ascendente. Signos de trombosis venosa crónica yugular interna y braquiocefálica izquierda, sin cambios. Cardiomegalia leve. Ateromatosis cálcica aórtica, coronaria y de vasos supraaórticos. Daño hepático crónico con ascitis leve.